Tomografía computada de tórax

Hallazgos:
Árbol traqueo-bronquial principal permeable. Parénquima pulmonar sin imágenes de condensación. Pequeño nódulo de 4 mm en el segmento posterior del LSD (Imagen 53). Corazón de tamaño normal. No se observa derrame pericárdico. Arteria subclavia derecha aberrante, con emergencia distal desde el cayado aórtico y trayecto retroesofágico, lo que constituye una variante de la normalidad. Origen directo del cayado aórtico de la arteria carótida común derecha. Resto de grandes vasos mediastínicos de trayecto y calibre normales Adenopatía paratraqueal inferior derecha de 11 mm. Linfonodos axilares bilaterales de hasta 21 mm. No se observa derrame pleural. Esqueleto torácico sin lesiones óseas destructivas.

Impresión diagnóstica:
Pequeño nódulo pulmonar derecho de aspecto indeterminado. Adenopatías mediastínicas derecha y axilares bilaterales